Informe de TC de tórax

Hallazgos:
Vía aérea principal permeable. Pequeña opacidad nodular en relación a cisura mayor izquierda (imagen 87) de 3 mm, inespecífica, sin cambios en relación con tomografia previa. No se observan condensaciones. No han aparecido otros nódulos. Superficies pleurales y pericárdicas sin alteraciones. Corazón de tamaño normal. Vasos mediastínicos de calibre y trayecto normal. El tronco de la arteria pulmonar mide 28 mm, la aorta ascendente mide 33 mm. Calcificaciones en arco aórtico. No se observan linfonodos mediastínicos de más de 10 mm. Esqueleto torácico sin lesiones destructivas. Reservorio de quimioterapia en pared torácica izquierda con catéter con extremo distal insinuado en vena cava superior.

Impresión:
Examen sin evidencias de diseminación de patología de base.